TC de tórax

Hallazgos:
Tráquea y bronquios principales permeables. Tubo traqueal a 21mm de la carina. Condensación y atelectasia en el segmento posterior del lóbulo superior derecho, en el segmento lateral del lóbulo medio, en la língula y de casi la totalidad de ambos lóbulos inferiores. Superficies pleurales y pericardio sin alteraciones. Corazón de tamaño normal. Grandes vasos mediastínicos de trayecto y calibre normales. Con calcificaciones aórticas, coronarias y en troncos supraaórticos. No se observan linfonodos mediastínicos aumentados de tamaño. Esqueleto torácico sin lesiones traumáticas ni infiltrativas evidentes.

Impresión:
Condensación y atelectasia de casi la totalidad de ambos lóbulos inferiores. Ateromatosis aórtica, coronaria y en troncos supraaórticos.